Hallazgos:
Vía aérea principal permeable. Opacidades en vidrio esmerilado bilaterales, algunas de morfología redondeada, que comprometen todos los lóbulos pulmonares, de distribución predominantemente periférica y, en menor medida, peribroncovascular, asociadas a focos de relleno alveolar. Atelectasias subsegmentarias bibasales. No se observa derrame pleural ni neumotórax. Grandes vasos mediastínicos de calibre normal. Corazón de tamaño normal. No se observa derrame pericárdico. Adenopatía hiliar derecha de 11 mm. No se aprecian lesiones óseas traumáticas ni destructivas. Osificación del ligamento longitudinal anterior entre T6 y T10. Considerar DISH.

Impresión:
Neumonía multifocal, con patrón altamente sugerente de COVID-19. Adenopatía hiliar derecha, posiblemente reactiva.